TC de tórax
Hallazgos: Tráquea y bronquios principales permeables. Grandes vasos mediastínicos de trayecto y calibre normal. Pequeñas placas ateromatosas calcificadas aorticas. No se observa imágenes de condensación. Retículo subpleural de predominio basal bilateral con escasas bronquiolectasias por tracción. No se observa panalización. Algunos pequeños nódulos pulmonares calcificados, benignos, de 3 mm en el segmento ápico-posterior del LSI (imagen 95) y pequeño linfonodo intrapulmonar adyacente a la cisura mayor derecha (imagen 149). Superficies pleurales sin alteraciones. No se observa derrame pleural. No se observa adenopatías. Corazón de tamaño normal. No se observa derrame pericárdico. Calcificaciones en arterias coronarias. Esqueleto torácico sin lesiones infiltrativas. Secuelas de fracturas costales posteriores derechas.
Impresión: Sin evidencias de diseminación secundaria. Enfermedad pulmonar intersticial fibrosante, con patrón de probable UIP. Ateromatosis aortocoronaria.